TC de tórax

Hallazgos:
Vía aérea principal permeable. Persiste la ocupación de bronquios para los segmentos lobares inferiores. Condensación con disminución de colon de ambos lóbulos inferiores, mayor a derecha, con áreas heterogéneas bilaterales en su espesor, más evidente a derecha, sin variaciones significativas. Disminución de las áreas con atenuación en vidrio esmerilado del lóbulo superior derecho, persistiendo el engrosamiento septal. Estabilidad del tamaño de las opacidades nodulares y pequeños focos de condensación en los lóbulos superiores, medio y de los segmentos superiores de ambos lóbulos inferiores. Severo derrame pleural bilateral, de mayor magnitud a izquierda, este último nódulos pleurales, sin variaciones significativas. Adenopatías hiliares, mediastínicas y abdominales sin cambios. Lesiones focales hepáticas y nódulo suprarrenal derecho sin cambios. Lesiones óseas líticas en cuerpos vertebrales inferiores, elementos posteriores de T4 y L2 y en manubrio esternal. Resto sin variaciones significativas.

Impresión:
Extensa condensación de lóbulos inferiores asociada a oclusión bronquial, sin cambios significativos. Severo derrame pleural bilateral, mayor izquierda, este último de aspecto neoplásico, sin cambios. Opacidades nodulares y focos de condensación pulmonar bilaterales, de aspecto neoplásico. Adenopatías hiliares, mediastínicas, abdominales, lesiones focales hepáticas, nódulo suprarrenal derecho y lesiones óseas líticas, de aspecto secundario.